Informe de TC de tórax

Hallazgos:
Tráquea y bronquios principales permeables, de calibre normal. Pulmones adecuadamente insuflados. Tenues opacidades en vidrio esmerilado mal delimitadas periféricas y en lóbulos superiores. No se observa neumotórax. Persistencia del leve derrame pleural izquierdo que determina atelectasia pasiva de los segmentos basales. Resolución del engrosamiento pleural secundario al tubo pleural. No se observa linfonodos mediastínicos mayores de 10 mm. Ha disminuido el edema del mediastino prevascular, se han resuelto las burbujas de gas. No se observan colecciones. Corazón de tamaño normal. Engrosamiento y mínimo derrame pericárdico. Grandes vasos mediastínicos de trayecto y calibre normal. Placas de ateromatosis aortica y de vasos supraaórticos y coronarios. Esqueleto torácico sin lesiones infiltrativas ni traumáticas evidentes. Cambios degenerativos de columna dorsolumbar. Secuelas de fractura del primer y segundo arcos costales izquierdos. Suturas metálicas del esternón continuas, esternotomía bien alineada, sin elementos de osteolisis.

Impresión:
Disminución del edema del mediastino prevascular. Áreas de vidrio esmerilado en lóbulos superiores de probable origen inflamatorio infeccioso. Signos de pericarditis. Ateromatosis aortocoronaria.